Tomografía computada de tórax

Descripción de hallazgos:
Vía aérea central permeable. Leve engrosamiento de las paredes bronquiales y pequeños tapones mucosos periféricos. No se observa focos de condensación. Nódulos sólidos en el segmento anterior del LID de 6 mm (imagen 162), segmento apical del LSD de 5 mm (imagen 44), y de 4 mm en el segmento inferior de la língula (imagen 166). Otros más pequeños con características de linfonodos intrapulmonares. Bandas atelectásicas en língula, LM y lóbulos inferiores. Trazas de enfisema centroacinar. No se observa derrame pleural. Corazón de tamaño normal. Pericardio fino. Grandes vasos mediastínicos de calibre normal. Origen común de ACC izquierda y tronco braquicefálico derecho, como variante. No se observa adenopatías mediastínicas. Tampoco hay evidencia de lesiones óseas destructivas.

Impresión diagnóstica:
Sin evidencia de neumonía. Signos de enfermedad de la vía aérea pequeña y leve enfisema pulmonar, que impresionan en contexto de hábito tabáquico. Pequeños nódulos pulmonares bilaterales, probablemente benignos (LUNG-RADS 3). Se sugiere controlar en 6 meses.